INFORME DE TC DE TÓRAX

DESCRIPCIÓN DE HALLAZGOS:
Árbol tráqueo-bronquial principal permeable. Pulmones sin imágenes de condensación. Pequeño nódulo subpleural paracisural derecho de 3 mm que puede corresponder a linfonodo intrapulmonar. No se observa derrame pleural ni neumotórax. Grandes vasos mediastínicos de trayecto y calibre normales. No se observa linfonodos mediastínicos aumentados de tamaño. Corazón de tamaño normal.

IMPRESIÓN:
Examen sin hallazgos significativos.